Informe de TC de tórax

Hallazgos:
Examen técnicamente adecuado, con buena opacificación de la arteria pulmonar y sus ramas. No se observan defectos de llene en el árbol arterial pulmonar compatibles con trombos. Tronco de la arteria pulmonar de 30 mm de diámetro. Cámaras cardiacas aumentadas de tamaño en forma difusa, con relación VD/VI < 1. Placas ateromatosas calcificadas aórticas. Arterias bronquiales prominentes. No se observan linfonodos mediastínicos aumentados de tamaño. Moderado derrame pleural bilateral mayor a derecha y regular cantidad de derrame pericárdico Árbol traqueo-bronquial principal permeable. Pulmones hipoinsuflados, con condensaciones atelectásicas basales posteriores bilaterales. No se observan nódulos sospechosos. Esqueleto torácico sin lesiones.

Impresión:
Examen sin evidencias de tromboembolismo pulmonar. Cardiomegalia. Diámetro de arteria pulmonar en limite normal alto sugerente de hipertensión pulmonar, correglacionar con antecedentes. Moderado derrame pleural bilateral mayor a derecha Derrame pericárdico Ateromatosis aórtica.